TC de tórax

Hallazgos:
Artefacto de movimiento lo que limita el estudio. Árbol tráqueo-bronquial principal permeable. Engrosamiento bronquial bilateral mayor en los lóbulos inferiores. Focos de relleno alveolar en ambas bases pulmonares, algunos nodulares predominantemente centrolobulillares, asociado a áreas en vidrio esmerilado. Imágenes de aspecto cicatricial con elementos de fibrosis en ambos ápices. Engrosamiento de septos interlobulillares y peribroncovascular de predominio central. No se observa derrame pleural. Grandes vasos mediastínicos de trayecto y calibre normal. Linfonodos paratraqueales inferiores e hiliares derechos levemente aumentados de tamaño, hasta 11 mm. Corazón de tamaño normal.

Impresión diagnóstica:
Signos de edema pulmonar Focos de relleno alveolar y nódulos centrolobulillares en ambas bases, compatible con cuadro infeccioso multifocal. Correlacionar con antecedentes clínicos.